TOMOGRAFÍA COMPUTADA DE TÓRAX
HALLAZGOS: Árbol tráqueo-bronquial principal permeable. A nivel de la pared torácica anterior derecha se observa una lesión sólida bien delimitada, extrapulmonar, y aparentemente extra pleural, hipervascular con centro hipodenso, que mide 36 x 38 x 34 mm, desplazando el parénquima pulmonar y los vasos mamarios internos adyacentes, sin invasión de dichas estructuras. No se observa imágenes de condensación ni nódulos. No se observa derrame pleural. Corazón de tamaño normal. Pericardio sin alteraciones. Grandes vasos mediastínicos de trayecto y calibre normal. No se observa linfonodos mediastínicos aumentados de tamaño.
IMPRESIÓN: Tumor sólido marcadamente vascularizado de pared torácica anterior derecha, extra pulmonar y aparentemente extra pleural, que no infiltra estructuras adyacentes, entre los diagnósticos diferenciales a considerar tumor de origen neurogénico (schwannoma).